TC de tórax

Descripción de hallazgos:
Tráquea permeable. Adenopatías supraclaviculares izquierdas, cervicales inferiores bilaterales, prevasculares, paratraqueales superiores e inferiores, subcarinales e hiliares bilaterales, siendo las de mayor tamaño las del hilio derecho, que se disponen agrupadas y determinan disminución de calibre del bronquio intermedio y de los bronquios lobares medio e inferior. Atelectasia parcial del lóbulo medio, con un área hipodensa en la región central, que se continúa con las adenopatías antes descritas. No se observa adenopatías axilares. Engrosamiento septal nodular y del intersticio axial bilateral central en lóbulos superiores, lóbulo medio y lóbulo inferior derecho. No se observa derrame pleural. Grandes vasos mediastínicos permeables. Corazón de tamaño normal. Leve derrame pericárdico. No se observa focos de condensación. Esqueleto torácico sin lesiones destructivas.

Impresión diagnóstica:
Adenopatías multicompartimentales, con predominio en el hilio derecho y compromiso linfático intrapulmonar, que pueden estar en contexto de síndrome linfoproliferativo. Como diagnóstico diferencial enfermedad granulomatosa (sarcoidosis). Leve derrame pericárdico.